Hallazgos: Adecuado contraste dearteria pulmonar y ramas principales. No se observa defectos de llene compatibles con trombos de tipo agudo ni crónico. Aumento de calibre del tronco arteria pulmonar hasta 33 mm. Corazón aumentado de tamaño, a expensas de las aurículas. Relación VD/VI menor de 1. Calcificaciones de la válvula aórtica y en el anillo mitral. Leve derrame pericárdico. Calcificaciones coronarias. Aorta torácica de calibre conservado, con placas de ateroma parcialmente calcificadas. Linfonodos mediastínicos de tamaño normal. No se observa adenopatías hiliares ni axilares. Derrame pleural bilateral leve, mayor a derecha. Vía aérea principal permeable. No se observa focos de condensación ni nódulos pulmonares sospechosos. Engrosamiento septal liso bilateral asociado a tenues opacidades en vidrio esmerilado perihiliares. Esqueleto torácico sin lesiones destructivas. No se observa nódulos ni masas que sugieran focos de hematopoyesis extramedular. Pequeños quistes de aspecto simple en el riñón izquierdo.
Impresión: Sin evidencias de tromboembolismo pulmonar. Signos de hipertensión pulmonar. Cardiomegalia. Signos de edema intersticial. Derrame pleural bilateral y derrame pericárdico. Ateromatosis aórtica y coronaria.